Descripción de hallazgos: Colección residual del hemitórax derecho, sin variaciones. Tráquea y bronquios permeables y de calibre normal. En el pulmón izquierdo persiste el compromiso de aspecto reticular de predominio periférico, asociado a bronquiectasias por tracción y áreas de aumento de densidad en vidrio esmerilado, que no han variado significativamente al comparar con estudio previo. No se han agregado focos de condensación ni nódulos. Superficie pleural izquierda normal. Grandes vasos de calibre conservado. Ateromatosis aórtica. Corazón de tamaño normal. No se observan linfonodos mediastínicos aumentados de tamaño. Glándulas suprarrenales normales. Calcificaciones en la pared vesicular.
Impresión diagnóstica: Neumonectomía derecha. Enfermedad pulmonar intersticial, sin cambios al comparar con estudio previo. Ateromatosis aórtica.